Informe de TC de tórax
Hallazgos: Examen técnicamente adecuado, con buena opacificación de la arteria pulmonar y sus ramas. No se observan defectos de llene en arterias pulmonares sugerentes de trombos. Tronco de la arteria pulmonar de 28 mm de diámetro. Cámaras cardiacas de tamaño conservado, con relación VD/VI < 1. Grandes vasos mediastínicos de calibre conservado, en particular, no se observan flap de disección, trombos agudos ni dilataciones aneurismáticas en la aorta torácica. Calcificaciones parietales en coronaria descendente anterior. No se observan linfonodos mediastínicos aumentados de tamaño. Superficies pleurales y pericardio sin alteraciones. Árbol traqueo-bronquial principal permeable. Pulmones adecuadamente insuflados, sin imágenes de condensación ni nódulos. Atelectasias subsegmentarias bibasales. Foco esclerótico de 6mm en el arco costal posterior de la quinta costilla derecha, probablemente corresponda a un foco de enostosis.
Impresión: Examen sin evidencias de tromboembolismo pulmonar ni síndrome aórtico agudo. Calcificaciones en arterias coronarias y ateromatosis aórtica.